INFORME DE TC DE TÓRAX
HALLAZGOS: Se obtuvo adecuada representación del territorio arterial pulmonar, con la inyección de medio de contraste endovenoso. Leve dilatación del tronco de la arteria pulmonar, que alcanza 3 cm. Se observan defectos de llene en las ramas segmentarias anterior del lóbulo superior derecho, basal posterior del lóbulo inferior izquierdo y anteromedial del lóbulo inferior izquierdo. En el parénquima pulmonar se advierte una opacidad periférica marginada por densidad en “vidrio esmerilado” que compromete el segmento basal posterior del lóbulo inferior derecho, compatible con infarto pulmonar. No observo derrame pleural. La relación de diámetro entre ventrículo derecho y ventrículo izquierdo es cercana a 1, y el septo interventricular se ha aplanado. Aorta torácica de calibre normal.
IMPRESIÓN: Tromboembolismo pulmonar multisegmentario. Hallazgos sugerentes de algún grado de sobrecarga del ventrículo derecho. Pequeño infarto pulmonar del lóbulo inferior derecho.